Descripción de hallazgos: Artefacto por movimiento respiratorio, especialmente hacia las bases pulmonares, que disminuye la calidad de imagen. Vía aérea principal permeable. No se observa focos de condensación ni nódulos pulmonares de carácter sospechoso. No se observa derrame pleural. Superficie pleural lisa. Grandes vasos mediastínicos permeables y de calibre conservado. Placas de ateroma parcialmente calcificadas aórticas y en los troncos supraaórticos. Corazón con leve aumento de tamaño de la aurícula izquierda. Calcificaciones en el plano valvular aórtico. No se observa derrame pericárdico. Glándula tiroides aumentada de tamaño por nódulos bilaterales. No se observa adenopatías. Pequeña hernia hiatal por deslizamiento. Acuñamiento del cuerpo vertebral T11, con mínimo desplazamiento del muro posterior hacia el canal raquídeo. Pequeña costilla cervical derecha, como variante anatómica. Secuela de fractura del 11º arco costal derecho.
Impresión: Sin evidencias de diseminación secundaria. Bocio nodular. Ateromatosis aórtica. Acuñamiento vertebral dorsal inferior.